Tomografía computada de tórax
Descripción de hallazgos: Adquisición en espiración. Examen con buena opacificación de la arteria pulmonar y sus ramas. No se observan defectos de llene en el árbol arterial pulmonar compatibles con trombos. Tronco de la arteria pulmonar de 25 mm de diámetro. Cámaras cardiacas de tamaño conservado, con relación VD/VI < 1. Origen común del tronco braquiocefálico y de la carótida común izquierda como variante anatómica. Resto de los grandes vasos mediastínicos sin alteraciones. Ateromatosis aórtica y de arteria coronarias. No se observan linfonodos mediastínicos aumentados de tamaño. Superficies pleurales y pericardio sin alteraciones. Árbol traqueo-bronquial principal permeable. Traqueocele derecho de 17 mm. Nódulos de base pleural, de 5 mm, en el segmento medial del lóbulo medio (imagen 168) y en la língula (imagen 184) sugerentes de linfonodos intrapulmonares. Bandas atelectásicas subsegmentarias bilaterales. Esqueleto torácico sin lesiones traumáticas ni infiltrativas evidentes.
Impresión: Examen sin evidencias de tromboembolismo pulmonar. Ateromatosis aórtica y de arterias coronarias.